INFORME DE TC DE TÓRAX
HALLAZGOS: Árbol traqueobronquial principal permeable. Pulmones sin imágenes de condensación. Nódulo pulmonar redondeado, contornos irregulares, de 6 mm de diámetro, , pequeña imagen de broncograma excéntrica ubicado en segmento superior de lóbulo inferior derecho (Imagen 192) que contacta superficie pleural, el cual no era visible en estudio previo, plantea diagnóstico diferencial entre lesión de naturaleza inflamatoria versus implante. No se identifica derrame pleural. Grandes vasos mediastínicos permeables, de trayecto normal. Tronco de arteria pulmonar mide 26 mm. Aorta ascendente mide 40 mm de diámetro. Corazón de tamaño normal, no se observa derrame pericardico. No se identifica adenopatías mediastínicas ni hiliares. Esqueleto torácico sin lesiones destructivas.
IMPRESIÓN: Nódulo pulmonar en segmento superior de lóbulo inferior derecho que puede corresponder a lesión inflamatoria o implante se sugiere controlar con tomografía no contrastada en 6 - 8 semanas.